Tomografía computada de tórax
Hallazgos: Árbol traqueo-bronquial principal permeable. Engrosamiento de las paredes bronquiales. Pulmones sin imágenes de condensación ni nódulos sospechosos. Áreas de retículo subpleural con bronquielectasias por tracción, sin panal ni claro gradiente ápico basal, sin cambios significativos respecto a estudio previo. En este estudio no son evidentes los focos de vidrio esmerilado descritos en el LII. Superficies pleurales y pericardio sin alteraciones. Corazón de tamaño normal. Ateromatosis calcificada aortica y coronaria. No se observan linfonodos mediastínicos aumentados de tamaño. Esqueleto torácico sin lesiones traumáticas ni infiltrativas evidente.
Impresión diagnóstica: Enfermedad pulmonar intersticial con elementos de fibrosis, sin cambios respecto a estudios previos. Disminución de los focos de vidrio esmerilado presentes en estudio anterior. Ateromatosis aortica - coronaria.